Informe de TC de tórax

Hallazgos:
Árbol tráqueo-bronquial principal permeable. Parénquima pulmonar sin imágenes de condensación. Se observan nódulos en los siguientes segmentos: Anterior del LSD: 3 mm. Lateral del lóbulo medio: 4 mm. Anterior LSI y língula: nódulos de 2 mm. Basal lateral del LII: 3 mm. Vasos mediastínicos calibre normal. La arteria pulmonar mide 26 mm, la aorta ascendente 24 mm y la descendente 18 mm. No se observa derrame pleural. No se observa linfonodos mediastínicos, hiliares ni parietales aumentados de tamaño. Corazón de tamaño normal. Pericardio sin alteraciones. Estructura ósea sin alteraciones significativas.

Impresión:
Pequeños nódulos pulmonares de naturaleza indeterminada.